Informe de TC de tórax
Hallazgos: Árbol traqueo bronquial principal permeable. Parénquima pulmonar de estructura conservada, sin focos de condensación. Dos nódulos pulmonares de 5 y 6 mm en segmento lateral de LM. Grandes vasos mediastínicos de calibre normal. Corazón de tamaño normal. Pericardio sin alteraciones. No se observan linfonodos mediastínicos mayores a 10mm. Esqueleto torácico sin alteraciones.
Impresión diagnóstica: Nódulos pulmonares derechos de naturaleza indeterminada.